TC de tórax

Hallazgos:
Árbol tráqueo-bronquial principal permeable. Pulmones hipoinsuflados. Cambios post quirúrgicos en relación a sitios de resección de los nódulos anteriormente descritos en los segmentos superiores de los lóbulos derecho e izquierdo y en el segmento basal lateral del LID. Estos cambios están caracterizados por áreas de condensación, pérdida de volumen y ocupación bronquial de los segmentos descritos. Se observa además compromiso del resto de los segmentos basales del LID con respeto del segmento medial. Condensación en vidrio esmerilado de distribución difusa probablemente dado por fenómenos hipoventilatorios. Engrosamiento de la cisura menor. No se observan los nódulos descritos en examen previo. Grandes vasos mediastínicos de trayecto y calibre normal. Calcificaciones parietales aórticas. Corazón de tamaño normal.. Calcificaciones en arterias coronarias Pequeños ganglios hiliares y mediastínicos calcificados. No se observa neumotórax. Enfisema de partes blandas en pared torácica bilateral mayor a derecha. No se observa derrame pleural. Imágenes hiperdensas y lineales en relación a los sitios de resección correspondientes a suturas.

Impresión:
Cambios post quirúrgicos secundarios a resección de las lesiones nodulares anteriormente descritas. Áreas de condensación en LID y en el segmento superior del LII. Atelectasias subsegmentarias. Ateromatosis cálcica aórtica y coronaria.